Tomografía computada de tórax

Hallazgos:
Tráquea y bronquios principales permeables. No se observan focos de condensación ni nódulos pulmonares sospechosos. Superficies pleurales sin alteraciones. Corazón aumentado de tamaño, a expensas de cavidades derechas, con cambios postquirúrgicos de conducto entre VD y tronco pulmonar, el que presenta calcificaciones parietales. Fina calcificación pericárdica anterior, a la altura de la aorta ascendente. No se observa derrame pericárdico. El tronco pulmonar proximal, en la zona de las calcificaciones, mide 20 x 27 mm, hacia distal mide 30 x 38 mm. La arteria pulmonar derecha proximal mide 27 x 23 mm , hacia distal está dilatada, así como las ramas lobares y segmentarias; la arteria pulmonar izquierda mide 21 x 19 mm, y las ramas distales lobares y segmentarias son pequeñas, en este estudio no contrastado. Aorta torácica de calibre normal, con arco aórtico derecho, los troncos supraaórticos y basal en el siguiente aorta, de derecha a izquierda: subclavia derecha, carótida común derecha, carótida común izquierda. No se identifica arteria subclavia izquierda. No se observan linfonodos aumentados de tamaño. Esqueleto tóracico sin lesiones traumáticas ni destructivas. Alambres de esternotomía continuos y calcificaciones distróficas en relación a la apófisis xifoides esternal, que improntan la pared lateral del VD.

Impresión:
Algunos signos de hipertensión pulmonar. Asimetría de ramas pulmonares, con ramas derechas de mayor calibre. Arco aórtico derecho. Calcificación pericárdica.